Informe de TC de tórax
Hallazgos: Árbol traqueo-bronquial principal permeable. No se observa imágenes de condensación. Patrón intersticial bilateral, caracterizado por opacidades reticulares, algunas bronquiectasias y bronquiolectasias por tracción y algunos focos de panalización de predominio periférico y bibasales. Moderado enfisema bilateral centrolobulillar y paraseptal, con algunas bulas, el mayor de ellas ubicado en el segmento posterior del LSD, de hasta 77 mm. No se observa nódulos pulmonares sospechosos. Pequeño nódulo calcificado basal izquierdo, benigno. No se observa derrame pleural. Corazón de tamaño normal, pericardio fino. Calcificaciones coronarias. Grandes vasos mediastínicos de trayecto y calibre normales. Placas de ateroma aórticas y en troncos supraaórticos. Linfonodos mediastínicos de hasta 10 mm. Esqueleto torácico sin lesiones traumáticas ni infiltrativas evidentes.
Impresión: Hallazgos compatibles con enfisema pulmonar asociado a fibrosis. Ateromatosis aortocoronaria y de troncos supraaórticos.